Hallazgos: Árbol traqueo- bronquial principal permeable. Cánula de traqueostomía bien posicionada. Artefacto por movimiento respiratorio hacia las bases pulmonares. No se observan focos de condensación. Atelectasias subsegmentarias en los lóbulos inferiores. No se observa derrame pleural ni pericárdico. Corazón de tamaño normal. Grandes vasos mediastínicos de trayecto y calibre normales. No se observan un linfonodos mediastínicos aumentados de tamaño. Esqueleto torácico sin lesiones traumáticas ni destructivas. Sonda enteral con extremo distal visible en estómago. Imagen sugerente de gas portal en el lóbulo hepático izquierdo, no visible en estudio previo.
Impresión: Atelectasias subsegmentarias en los lóbulos inferiores. Imagen sugerente de gas portal hepático. Se sugiere evaluar dirigidamente.